TC de tórax

Hallazgos:
Examen técnicamente adecuado, con un buena opacificación de la arteria pulmonar y sus ramas. No se identifican defectos de llene en el árbol arterial pulmonar compatibles con trombos. Tronco arteria pulmonar de 29 mm. Cámaras cardíacas de tamaño conservado, con relación VD / VI menor a 1. Falta de llene de la orejuela izquierda, que impresiona más bien por artefacto de flujo. Grandes vasos mediastínicos de trayecto y calibre normal. Placas parietales calcificadas aórticas, coronarias y en vasos supraaórticos. Linfonodos mediastínicos de tamaño normal. Superficies pleurales sin alteraciones. Mínima cantidad de líquido pericárdico. Árbol traqueo-bronquial principal permeable, leve engrosamiento bronquial y escasas secreciones en tráquea y bronquio fuente derecho. No se observan focos de condensación. Escasa atelectásicas bandas subsegmentarias en lóbulo inferior izquierdo y lóbulo medio. Pequeñas nódulos pulmonares bilaterales menores de 6 mm y otros dos de 7 mm en lóbulos superior derecho lóbulo medio. Enfisema centrolobulillar moderado y paraseptal sustancial de predominio en lóbulos superiores. No se identifican lesiones óseas de aspecto agresivo.

Impresión:
Estudio sin evidencia tromboembolismo pulmonar. Nódulos pulmonares, indeterminados. Moderado enfisema centrolobulillar. Ateromatosis aórtica, coronaria y de vasos supraaórticos.